TC de tórax

Hallazgos:
Se logra adecuado contraste a nivel de arteria pulmonar y ramas segmentarias. Se observan defectos de llene compatibles con trombos, en rama interlobar derecha con extensión hacia ramas del lóbulo inferior derecho, en rama del segmento singular , y rama basal comun de la arteria del lóbulo inferior izquerido. Focos de condensación periféricas triagulares en segmento lateral del LM, segmento basal posterior del LID y segmento inferior de la língula, sugerentes de infartos pulmonares o focos de hemorragia. Arteria pulmonar a nivel de la bifurcación de calibre normal : 25 mm Cámaras cardiacas de tamaño normal, sin desviación de septo y con relación VD/VI menor a 1. Árbol tráqueo-bronquial principal permeable. Grandes vasos mediastínicos de trayecto y calibre normal. No se observa derrame pleural. Linfonodos hiliares discreamente aumentados de tamaño

Impresión:
TEP central y periferico, sin signos de sobrecarga ventricular.